TOMOGRAFÍA COMPUTADA DE TÓRAX

HALLAZGOS:
Los focos de relleno alveolar bilaterales, de distribución peribronquial y subpleural no han desaparecido. Nódulo calcificado de 4mm de diámetro en el segmento superior del lóbulo inferior derecho. Nódulo calcificado de 3mm de diámetro en el segmento anterior del lóbulo superior derecho No se observa derrame pleural. No se observa linfonodos mediastínicos aumentados de tamaño. Corazón de tamaño normal. Nódulos tiroideos sin variaciones. Estructura ósea sin alteraciones Grandes vasos mediastínicos de trayecto y calibre normal. Aorta con calcificaciones parietales.

IMPRESIÓN DIAGNÓSTICA:
Condensaciones pulmonares multifocales bilaterales sin cambios.